INFORME DE TC DE TÓRAX

HALLAZGOS:
Focos de condensación aplanados y periféricos en ambos lóbulos superiores, con pequeños bronquios distorsionados y dilatados en su espesor. Enfisema paraseptal y centroacinar comprometiendo en mayor grado los lóbulos superiores. Pequeño foco de condensación en banda en el segmento medial del lóbulo medio. También se observa una banda densa de aspecto residual en el segmento lingular inferior. Nódulo de 3,8 mm de diámetro en el segmento basal posterior del lóbulo inferior izquierdo. En ambos lóbulos inferiores se observa algunas áreas de atenuación en vidrio esmerilado aisladas. No se observa derrame pleural. Cámaras cardiacas de tamaño normal. Calcificaciones parietales aorticas y en arterias coronarias.